TC de tórax
Hallazgos: Examen técnicamente limitado por artefacto de movimiento respiratorio. Árbol traqueo-bronquial principal permeable. Pulmones poco insuflados, con algunas imágenes de vidrio esmerilado en segmentos basales izquierdos, asociados a bandas atelectásicas subsegmentarias bilaterales de predominio izquierdo. No se observan imágenes de condensación ni nódulos. No se observa derrame pleural ni pericárdico. Corazón de tamaño normal. Grandes vasos mediastínicos de trayecto y calibre normales. La aorta presenta algunas placas de ateroma calcificada. No se observan linfonodos mediastínicos aumentados de tamaño. Esqueleto torácico sin lesiones.
Impresión: Los hallazgos descritos en segmentos basales izquierdos, asociados a bandas atelectásicas subsegmentarias bilaterales de predominio izquierdo son inespecificos. No se puede descartar su origen infeccioso. Correlacionar con cuadro clinico.